TOMOGRAFÍA COMPUTADA DE TÓRAX
ANTECEDENTES: Cáncer de vesícula biliar, sospecha de progresión. Se cuenta con examen de mayo de 2018.
HALLAZGOS: Vía aérea principal permeable. Leve engrosamiento bronquial en el lóbulo superior derecho. No se observa condensaciones ni nódulos pulmonares sospechosos, tampoco derrame pleural. Grandes vasos mediastínicos permeables y de calibre conservado. Escasas placas de ateroma parcialmente calcificadas parietales aórticas. Reservorio de quimioterapia subcutáneo pectoral derecho, con extremo de catéter en vena cava superior. Corazón de tamaño conservado. Leve calcificación del anillo mitral. No se observa derrame pericárdico. No se observa adenopatías. Esqueleto torácico sin lesiones infiltrativas. Acuñamientos vertebrales dorsales medios e inferiores múltiples. Foco esclerótico en la apófisis espinosa de T2, posiblemente corresponda a foco de enostosis, sin cambios.
IMPRESIÓN DIAGNÓSTICA: Sin evidencias de diseminación secundaria. Acuñamientos vertebrales múltiples.